INFORME DE TC DE TÓRAX

HALLAZGOS:
Tráquea y bronquio central permeables. Opacidad de aspecto cicatricial en el lóbulo inferior izquierdo. En el mediastino linfonodo inferior derecho paratraqueal, mide 10 mm. Pequeños linfonodos aumentados de tamaño, en la región prevascular, por delante del arco aórtico. Aorta y arteria pulmonar de calibre normal. Corazón de tamaño conservado. Derrame pericárdico laminar. Persisten lesiones óseas escleróticas sin variaciones significativas.

IMPRESIÓN DIAGNÓSTICA:
Control de neoplasia prostática, adenopatías mediastínicas de leve menor tamaño que en estudio previo. Implantes secundarios óseos sin variación. INFORME PACIENTE PROTOCOLO SEGÚN RECIST LESIONES TARGET Nº Órgano Subsitio Medidas (mm) 1 Mediastino paratraqueal derecho 10 Sumatoria Total 10 LESIONES NO TARGET Nº Órgano Subsitio 1 mediastino Paratraqueal superior derecho Presente Ä 2 Pulmon, nodulo 2 mm LSD Presente Ä 3 Pulmon nodulo 2 mm LSI Presente Ä 4 Osea, lesion esclerotica Columna dorsal Presente Ä 5 Osea, lesion esclerotica Esternon y costillas Presente Ä 6 cuello supraclaviculares Presente 7 cuello Cervicales inferiores Presente Ä LESIONES NUEVAS : no hay